TC de tórax

Hallazgos:
Árbol traqueo-bronquial principal permeable. Pulmones sin imágenes de condensación ni nódulos. Trazas de enfisema centrolobulillar bilateral. Pequeños quistes pulmonares de hasta 7 mm, inespecíficos. Superficies pleurales y pericardio sin alteraciones. Corazón de tamaño normal. Grandes vasos mediastínicos permeable, con leve dilatación de la aorta descendente proximal hasta 35 mm. Placas de ateroma hipodensas en la aorta descendente. Arteria bronquial proximal prominente. No se observa linfonodos mediastínicos aumentados de tamaño. Esqueleto torácico sin evidencia de lesiones traumáticas ni destructivas. Nódulo tiroideo del lóbulo derecho hipodenso de aproximadamente 12 mm.

Impresión:
Enfisema pulmonar. Ateromatosis aórtica. Nódulo tiroideo derecho.